TC de tórax
Hallazgos: Sospecha de neumonía bilateral Covid 19, no se cuenta con exámenes previos. Hallazgos. Vía aérea principal permeable. Moderado derrame pleural bilateral, algo mayor a derecha, con densidad de agua y sin signos de loculación. Focos de condensación y vidrio esmerilado parcheados peribroncovasculares bilaterales, algo mayores en los lóbulos superiores. Engrosamiento septal liso pulmonar bilateral. No se observa neumotórax. Grandes vasos mediastínicos de calibre normal, algunas calcificaciones parietales en aorta descendente. Corazón de tamaño normal, no se observa derrame pericárdico. Calcificaciones en arterias coronarias. Linfonodos mediastínicos de hasta 10 mm, algunos linfonodos calcificados hiliares izquierdos y subcarinales. Sin lesiones óseas de carácter agresivo.
Impresión: Signos de edema pulmonar. Derrame pleural bilateral moderado. Focos de condensación y vidrio esmerilado bilaterales, que pueden estar en contexto de edema o ser de origen inflamatorio - infeccioso, en este último caso, su patrón es atípico para Covid 19. Ateromatosis aortocoronaria.